TC DE TÓRAX

DESCRIPCIÓN DE HALLAZGOS:
Árbol traqueo-bronquial principal permeable. Extenso derrame pleural derecho, que condiciona atelectasia de los segmentos inferiores del LID y de parte del lóbulo medio. Pequeño nódulo poligonal de 2 mm en el segmento lateral del lóbulo medio. Superficies pleurales y pericardio sin alteraciones evidentes. Corazón de tamaño normal. Grandes vasos mediastínicos de trayecto y calibre normales. La aorta ascendente mide 27 mm y el tronco de la arteria pulmonar 20 mm. No se observan linfonodos mediastínicos aumentados de tamaño. Hígado de contornos irregulares, con aumento del lóbulo izquierdo, sin observarse lesiones focales en esta fase. Se observa líquido perihepático. Bazo aumentado de tamaño, mide hasta 15 cms, asociado a circulación colateral a nivel del hilio.

IMPRESIÓN DIAGNÓSTICA:
Extenso derrame pleural derecho, asociado a atelectasias pasivas del LID y del lóbulo medio. Pequeño nódulo pulmonar de aspecto inespecífico. Signos de daño hepático crónico e hipertensión portal.